TC de tórax

Descripción de hallazgos:
Se obtiene adecuada opacificación de la arteria pulmonar y de sus ramas principales. No se identifican defectos en el árbol arterial pulmonar compatibles con trombos. Corazón de tamaño conservado, con adecuada relación VD / VI. Calcificaciones en vasos coronarios. El tronco de la arteria pulmonar mide 32 mm. Aorta torácica y troncos vasculares supraaórticos de calibre conservado, con placas ateromatosas mixtas. Pericardio fino, sin derrame. Derrame pleural bilateral, leve derecho y laminar izquierdo Escasa insuflación pulmonar y artefacto de movimiento que limita la evaluación parenquimatosa. En este contexto se identifican algunas imágenes de relleno alveolar bilateral de predominio perihiliar asociado a engrosamiento liso de los septos, que pudieran ser de origen congestivo.. También se identifican algunas opacidades de relleno alveolar hacia las bases, estos últimos asociados a engrosamiento bronquial y de los septos. Bronquiectasias y bronquiolectasias asociado retículo en ambas bases pulmonares. No identifico linfonodos mediastínicos mayores de 10 mm. Esqueleto torácico sin lesiones agresivas evidentes. Secuelas de fracturas de arcos costales anteriores derechos.

Impresión:
Estudio sin evidencia de trombo embolismo pulmonar. Signos de congestión pulmonar. Opacidades parenquimatosas bibasales asociadas a engrosamiento bronquial, pudieran ser origen inflamatorio infeccioso sobreagregado. Leve derrame pleural bilateral. Dilatación del tronco de la arteria pulmonar. Ateromatosis aortocoronaria y de vasos supraaórticos. Bronquiectasias y retículo bilateral bibasal, puedan estar en contexto de una enfermedad intersticial difusa fibrosante, considerar reevaluar una vez resuelto el cuadro agudo actual.